Tomografía computada de tórax
Descripción de hallazgos: Tráquea y bronquios principales de calibre normal, permeables. Secreciones traqueobronquiales y engrosamiento bronquial difuso. Pequeño divertículo traqueal posterolateral derecho. Múltiples nódulos pulmonares sólidos irregulares y condensaciones masiformes retráctiles en ambos campos pulmonares, de distribución predominantemente periférica y en las bases, las de mayor tamaño de centro hipodenso, posiblemente necrótico. Extenso enfisema pulmonar paraseptal y centrolobulillar de predominio en lóbulos superiores, con una bula apical de 34 mm a derecha. Leve derrame pleural bilateral y engrosamiento pleural irregular con algunas áreas nodulares. Corazón de tamaño normal. Arteria pulmonar de calibre conservado. Aorta de calibre y trayecto normales, con placas de ateroma calcificadas, en arteria subclavia izquierda y en ramas principales en segmentos abdominales visibles. Adenopatías paratraqueales inferiores, subaórtica, paraaórtica, subcarinales e hiliares bilaterales, hastata 16 mm. También se identifica adenopatías paracardíacas derechas, mamarias bilaterales y supraclaviculares izquierdas, esta última de 24 mm y con centro hipodenso, comprime la vena yugular interna ipsilateral, que se encuentra permeable. Glándula tiroides aumentada de tamaño, con nódulos bilaterales de hasta 18 mm. Esqueleto torácico sin lesiones óseas destructivas evidentes. Lesión masiforme hipovascular que rodea parcialmente el tronco celíaco y sus ramas principales e impresiona estar en continuidad con una lesión de similares características en relación al cuerpo y cola del páncreas. Asocia la presencia de adenopatías peripancreáticas de hasta 10 mm. Engrosamiento nodular suprarrenal izquierdo de 17 mm. Líquido libre peritoneal laminar en gotera parietocólica izquierda y aumento de la densidad del tejido adiposo omental izquierdo.
Impresión: Nódulos y masas pulmonares bilaterales de aspecto neoplásico, pudiera ser un primario pulmonar multifocal o ser de origen secundario. Engrosamiento pleural bilateral asociado a leve derrame. Múltiples adenopatías mediastínicas, hiliares, mamarias supraclavicular izquierda y abdominales. Extenso enfisema pulmonar. Lesión masiforme pancreática y retroperitoneal, asociada a adenopatías regionales, de aspecto neoplásico. Nódulo suprarrenal izquierdo de naturaleza indeterminada. Ateromatosis aórtica. Bocio nodular.